INFORME DE TC DE TÓRAX

HALLAZGOS:
Tráquea y vía aérea central permeables, de calibre normal, sin lesiones evidentes. Una lesión nodular del segmento apical del lóbulo superior derecho ha disminuido de tamaño, de aproximadamente 10 mm en estudio previo a 7 mm en estudio actual. En la región central del segmento ápico-posterior del lóbulo superior izquierdo ha aparecido una lesión nodular previamente no visible, y que mide 7 mm. Una lesión ubicada en el segmento posterior del lóbulo superior derecho ha disminuido significativamente de tamaño, de modo que actualmente es apenas perceptible, la lesión pulmonar de mayor tamaño previamente visible, ubicada en el lóbulo superior derecho segmento basal posterior, y lóbulo inferior izquierdo segmento basal posterior han disminuido ambas de tamaño, y en el presente control miden aproximadamente 2,7 y 3,4 cm. No se observan lesiones cavitadas. En el mediastino el corazón y los grandes vasos son de calibre y trayecto normal, no hay derrame pleural ni derrame pericárdico.

IMPRESIÓN DIAGNÓSTICA:
Control de infección micótica pulmonar, que muestra disminución de tamaño de la mayor parte de las lesiones, y aparición de una nueva lesión nodular en el lóbulo superior izquierdo.